TC de tórax

Descripción de hallazgos:
Árbol traqueo-bronquial principal permeable. No se observan focos de condensación. Algunas opacidades pulmonares peribronquiales focalizadas en el segmento superior del LID, que pueden ser de origen inflamatorio-infeccioso. Nódulo pulmonar calcificado de 4 mm en el segmento superior del LID de aspecto benigno y de 3 mm en el segmento basal ántero-medial del LII de naturaleza indeterminada. Superficies pleurales y pericardio sin alteraciones. Corazón de tamaño normal. Grandes vasos mediastínicos de trayecto y calibre normales. Linfonodos mediastínicos de tamaño normal. Clips metálicos mediastínicos en el contexto de cirugía de revascularización miocárdica. Tiroides heterogénea con un nódulo bien delimitado tiroídeo izquierdo de 11 mm y otros menos definidos. Esqueleto torácico sin alteraciones significativas. Suturas metálicas de esternotomía.

Impresión:
Algunas opacidades pulmonares peribronquiales en el LID de aspecto inflamatorio, que pueden ser de origen infeccioso. Nódulos tiroídeos.